TC DE TÓRAX

HALLAZGOS:
Árbol traqueo-bronquial permeable. Masa sólida paravertebral izquierda que impresiona originarse en la pared torácica, presenta realce heterogéneo, contornos lobulados, que mide 63 x 67 mm en su eje mayor en el plano axial (imagen 101, serie 2), a nivel de T5, con fractura y destrucción de arco posterior de 5° costilla izquierda y de las apófisis transversas izquierdas de T4 y T5 e invasión hacia hacia la pleura, desplazando el parénquima pulmonar adyacente y extendiéndose hasta la musculatura paravertebral izquierda. A nivel de T5 ingresa al canal raquídeo, comprimiendo la médula espinal. Presenta un fino plano de clivaje adiposo con el aspecto posterior de la aorta descendente. Área focal de vidrio esmerilado asociado a un quiste aéreo de pared fina de 7 mm, que en conjunto miden 28 mm, periférica en el segmento posterior del lóbulo superior derecho. Nódulo en vidrio esmerilado en el segmento apical del lóbulo superior derecho de 4 mm (imagen 48). No se observa derrame pleural. Pericardio sin alteraciones. Corazón de tamaño aumentado por dilatación de la aurícula izquierda. Calcificaciones coronarias. Grandes vasos mediastínicos de trayecto y calibre normal. En mediastino anterior se observa nódulo sólido de 23 x 23 mm, de bordes bien definidos. Pequeños linfonodos retrocrurales derechos de hasta 6 mm. No se observa otras lesiones óseas de aspecto destructivo. Secuela de fractura en 3 arco costal izquierdo. Nódulo tiroideo derecho de 25 mm heterogéneo. Hernia hiatal por deslizamiento. Quiste parapiélico renal derecho. Dilatación de la vía biliar intra y extrahepática, alcanzando 18 mm en el colédoco.

IMPRESIÓN DIAGNÓSTICA:
Masa paravertebral dorsal izquierda de la pared torácica, de aspecto neoplásico, con compromiso costal, vertebral e invasión del canal raquídeo. Nódulo en vidrio esmerilado asociado a lesión quística en lóbulo superior derecho, que puede ser de origen neoplásico. Nódulo sólido mediastínico anterior, de naturaleza indeterminada. Nodulo tiroideo derecho. Hernia hiatal por deslizamiento. Cardiomegalia. Dilatación de la vía biliar.